Informe de TC de tórax

Hallazgos:
Árbol traqueo-bronquial principal permeable. Traqueocele en su tercio superior. No se observan imágenes de condensación ni nódulos. No se visualizan opacidades en vidrio esmerilado multisegmentarias descritas en estudio previo. Superficie pleural y pericardio sin alteraciones. Grandes vasos mediastínicos de calibre y trayecto normales. Pequeña placa ateromatosa calcificada parietal en arco aórtico. Corazón de tamaño normal. No se observan linfonodos mediastínicos aumentados de tamaño. Esqueleto torácico sin alteraciones. Reservorio de quimioterapia en región torácica alta derecha, con catéter extremo distal del catéter en vena cava superior. Sutura metálica de anastomosis esófago-yeyunal amplia.

Impresión diagnóstica:
Examen sin evidencias de diseminación torácica de primario conocido. Ateromatosis cálcica aórtica.